Informe de TC de tórax
Descripción de hallazgos: Árbol traqueo bronquial principal permeable. Pequeño traqueocele póstero-lateral derecho. No se observan imágenes de condensación. Nódulos pulmonares pequeños y granulomas sin cambios al comparar con examen previo. Enfermedad pulmonar intersticial con discreta disminución del vidrio esmerilado y leve aumento de la reticulación. El resto permanece sin cambios. No se observa derrame pleural ni neumotórax. Grandes vasos mediastínicos de trayecto y calibre normal. Linfonodos mediastínicos de tamaño normal. Corazón de tamaño normal. Derrame pericárdico de menor cuantía que en examen previo. Dilatación esofágica.
Impresión: Enfermedad pulmonar intersticial con patrón sugerente de NSIP, sin cambios significativos en comparación con examen previo. Dilatación del esófago, secundario de su enfermedad de base. Leve derrame pericárdico.